TC de tórax
Hallazgos: Árbol traqueo-bronquial principal permeable. No se observa focos de condensación ni nódulos mayores de 5 mm. Persisten los nódulos centrolobulillares, algunos con distribución en “árbol en brote”, en la periferia de segmento apical derecho y posterior del LSD, aumentando en el segmento posterior del LSI, asociado a tapones mucosos de algunos bronquios subsegmentarios. Los nódulos centrolobulillares en segmento basal posterior del LID se han resuelto casi totalmente. Leve enfisema centrolobulillar. Superficie pleural y pericardio sin alteraciones. Corazón de tamaño normal. Prótesis valvular mitral. Grandes vasos mediastínicos permeables y de calibre normal. Aorta elongada, arterias carotideas tortuosas. Ateromatosis aortocoronaria. No se observa adenopatías mediastínicas ni hiliares. No se observa lesiones óseas traumáticas ni destructivas. Suturas de esternotomía continuas.
Impresión: Signos de bronquiolitis bilateral, con regresión en LID y aumento en LSI. Enfisema pulmonar leve. Ateromatosis aortocoronaria.